Informe de TC de tórax
Descripción de hallazgos: Árbol traqueo-bronquial principal permeable. Secreciones escasas adosadas a la pared a nivel de la tráquea. Artefacto por movimiento respiratorio, mayor hacia las bases. No se observa focos de condensación ni nódulos pulmonares sospechosos. Atelectasias bibasales. No se observa derrame pleural ni pericárdico. Corazón aumentado de tamaño. Tronco de la arteria pulmonar de calibre aumentado, mide 32 mm. Defectos de llene lineales segmentario y subsegmentarios bilaterales, sin cambios Resto de grandes vasos de trayecto y calibre normales.Ateromatosis de la aorta. Catéter venoso central derecho con extremo distal en vena cava superior. No se observa ganglios mediastínicos aumentados de tamaño. Fracturas antiguas de los arcos posteriores de la 10°,11° y 12°costillas izquierdas. Nódulo tiroideo derecho, sin cambios.
Impresión diagnóstica: Secuelas de tromboembolismo pulmonar crónico bilateral. Signos de hipertensión pulmonar. Ateromatosis aórtica. Fracturas costales antiguas izquierdas.